TC DE TÓRAX
DESCRIPCIÓN DE HALLAZGOS: Aorta torácica permeable, sin imágenes parietales hiperdensas ni flap de disección. Presenta algunas placas de ateroma parcialmente calcificadas parietales. La aorta descendente mide 30 mm. Orígenes de los troncos supraaórticos permeables y de calibre normal. El tronco de la arteria pulmonar es de calibre normal. No se observa defectos de llene sugerentes de trombos en la circulación arterial pulmonar principal. Corazón con leve crecimiento de la aurícula izquierda. Calcificaciones en arterias coronarias. Linfonodos mediastínicos normales, algunos calcificados. No se observa derrame pleural. Vía aérea principal permeable. No se observan focos de condensación ni nódulos pulmonares sospechosos. Atelectasias subsegmentarias en el lóbulo medio y lóbulos inferiores. Tenues opacidades reticulares pulmonares periféricas, de predominio en lóbulos superiores. Bronquiolectasias asiladas en segmento lingular inferior. Pequeña placa pleural calcificada en el lóbulo superior derecho. Esqueleto torácico sin lesiones destructivas. Imagen nodular hipodensa de 6 mm en el lóbulo tiroideo derecho. Pequeña hernia hiatal por deslizamiento.
IMPRESIÓN: Ateromatosis aortocoronaria. Escasos cambios fibróticos pulmonares bilaterales. Pequeña hernia hiatal por deslizamiento.